Hallazgos: Árbol traqueo-bronquial principal permeable. Pulmones adecuadamente insuflados. No se observa imágenes de condensación. Nódulo pulmonar de 10 mm en el segmento posterior del lóbulo superior derecho, en contacto con la cisura oblicua mayor y retrayendo discretamente la pleura visceral, con una calcificación gruesa excéntrica (imagen107 serie 1). Superficies pleurales y pericárdicas sin alteraciones. Corazón de tamaño normal. Grandes vasos mediastínicos de calibre y trayecto normales. No se observa linfonodos mediastínicos aumentados de tamaño. Esqueleto torácico sin lesiones destructivas.
Impresión: Nódulo del lóbulo superior derecho, que posiblemente corresponde a una lesión cicatricial. Por seguridad se recomienda controlar.